Tomografía computada de tórax
Descripción de hallazgos: Tráquea y bronquios permeables, de calibre conservado. En la língula se observa un quiste de pared fina, que no presenta cambios en su tamaño ni morfología al comparar con estudio anterior. No se observan otras lesiones quísticas. Superficies pleurales normales, sin derrame. Grandes vasos y corazón sin cambios. Linfonodos hiliares y mediastínicos normales.
Impresión: Quiste pulmonar izquierdo sin cambios al comparar con estudio previo.